TC de tórax
Hallazgos: Árbol tráqueo-bronquial principal permeable. Extensas densidades reticulares subpleurales bilaterales simétricas, asociadas a bronquiolectasias por tracción con un gradiente de distribución ápico basal. Además se aprecian opacidades en vidrio esmerilado, de menor cuantía respecto al retículo. Pulmones sin imágenes de condensación ni nódulos sospechosos. Superficies pleural y pericárdica sin alteraciones. No se observa linfonodos mediastínicos aumentados de tamaño. Corazón de tamaño normal. Grandes vasos mediastínicos de calibre normal. Arteria subclavia izquierda se origina en el tercio distal del cayado aórtico y presenta un trayecto retroesofágico. Esqueleto óseo torácico sin lesiones destructivas. Cálculo parcialmente calcificado vesicular de 17 mm.
Impresión: Enfermedad pulmonar intersticial difusa con elementos de fibrosis y patrón tipo UIP. Arteria subclavia izquierda de origen aberrante y trayecto retroesofágico. Colelitiasis.